INFORME DE TC DE TÓRAX

DESCRIPCIÓN DE HALLAZGOS:
Árbol tráqueo-bronquial principal permeable. Grandes vasos mediastínicos de trayecto y calibre normal. Han aparecido múltiples nódulos pulmonares bilaterales de distribución difusa asociada a engrosamiento de septos interlobulillares. Extensa condensación con broncograma aéreo que compromete principalmente língula y lobulo inferior izquierdo. Moderado derrame pleural a izquierda, con burbujas de gas en su interior (antecedente de punción). Aumento de grosor nodular de la pleura. Linfonodos mediastínicos aumentados de tamaño, hasta 2 cms pretraqueales. Corazón de tamaño normal. Cateter de quimioterapia con extremo distal en vena cava superior. Dilatacion dentro de rangos patológicos de intestino delgado. Fractura en relación a lesión litica en el arco posterior de la quinta costilla izquierda. Aplastamiento parcial del cuerpo vertebral D8.

IMPRESIÓN:
De acuerdo antecedentes clínicos, los hallazgos descritos son compatibles con enfermedad metastásica de primario conocido.. Derrame pleural izquierdo con condensación atelectasica del pulmon adyacente. Dilatacion patológica de intestino delgado, sugerente de obstrucción intestinal.